Informe de TC de tórax

Descripción de hallazgos:
Arbol tráqueo bronquial principal permeable. Persiste impactación mucosa del bronquio para el segmento anterior del lóbulo superior derecho, con opacidad en vidrio esmerilado y algunas áreas de condensación del mismo segmento, que impresionan de mayor densidad que en examen previo. Patrón en mosaico difuso, sin cambios respecto a examen previo. Atelectasia parcial del lóbulo medio y lóbulo inferior derecho. Leve neumotórax anterior derecho, con tubo de drenaje pleural en su interior. Rodeando el extremo distal del tubo, una colección densa de 50 UH, con algunas burbujas aéreas en su interior, que posiblemente corresponde a un coágulo. Derrame pleural derecho de leve cuantía con tabiques hacia anterior, de densidad aumentada hasta 30 UH, que corresponder a líquido serohemático. Enfisema subcutáneo cervical y de pared torácica derecha. Filtro de vena cava inferior. El resto del examen sin cambios significativos.

Impresión diagnóstica:
Leve neumotórax derecho. Leve derrame pleural derecho con tabiques hacia anterior, y una imagen sugerente de coágulo rodeando el extremo distal del tubo de drenaje pleural. Enfisema subcutáneo cérvico-torácico derecho. Atelectasia parcial del lóbulo medio y lóbulo inferior derecho. Resto del examen sin cambios significativos que consignar.